Tomografía computada de tórax
Hallazgos: Árbol traqueo-bronquial principal permeable. No se observa imágenes de condensación ni nódulos mayores de 5 mm. Leve aumento de las opacidades en vidrio esmerilado en el LSD. Leve enfisema paraseptal, estable. Superficies pleurales y pericardio sin alteraciones. Corazón de tamaño normal. Grandes vasos mediastínicos de trayecto y calibre normales. Ateromatosis cálcica aortocoronaria. No se observa adenopatías mediastínicas ni retrocurales. No se observa lesiones óseas destructivas. Cambios degenerativos de la columna dorsal. Reservorio de quimioterapia en hemitórax derecho con extremo distal de catéter insinuado en aurícula derecha. Pequeños nódulos hipodensos tiroideos derechos.
Impresión diagnóstica: Leve aumento de las opacidades en vidrio esmerilado en el lóbulo superior derecho, de aspecto inflamatorio. Ateromatosis aortocoronaria. Leve enfisema pulmonar.